Hallazgos: Vía aérea principal permeable. No se observa focos de condensación ni nódulos pulmonares sospechosos. Pequeños nódulos bilaterales de hasta 3 mm. Opacidad subpleural basal izquierda de aspecto no agresivo, posiblemente atelectásica. Mínimo enfisema paraseptal en lóbulos inferiores. No se observa derrame pleural. Grandes vasos mediastínicos permeables y de calibre normal. Corazón de tamaño normal. Linfonodos mediastínicos de tamaño normal. Esqueleto torácico sin lesiones destructivas. Pequeño nódulo hipodenso en el istmo tiroideo de 5 mm.